Hallazgos:
Prótesis en aorta ascendente que presenta un diametro máximo de 31 mm. Moderada cantidad de líquido periprótesica aórtica con un grosor máximo de 18 mm, con densidad de hasta 35 UH. No hay evidencias de extravasación de contraste, Cayado y aorta descendente de calibre y trayecto conservados. Placas de ateroma calcificadas. Se identifica pequeña colección mediastinica de 27 x 18 mm, con realce parietal periférico que presenta una densidad aproximada de 30 UH, que comprime la pared libre de la aurícula derecha. No hay presencia de gas en el mediastino. Medidas de la aorta: Segmento Medida (mm) Anillo valvular aórtico 21 Porción sinusal 28 Unión sino-tubular 24 Aorta ascendente (protesis) 31 Arco aórtico 30 Istmo 29 Aorta descendente 30 Aorta infradiafragmática 27 Tronco de la arteria pulmonar de 18 mm de diámetro. Corazón de tamaño normal. Leve cantidad de liquido pericardico. Linfonodos mediastínicos de tamaño normal. Linfonodo cervical inferior izquierdo levemente aumentado de tamaño, sin cambios. Leve derrame pleural izquierdo, con densidad en rango líquido. Árbol traqueo-bronquial principal permeable. Pulmones adecuadamente insuflados, sin imágenes de condensación ni nódulos. Enfisema centrolobulillar y paraseptal. Atelectasias basales izquierdas. Resto de examen pulmonar sin cambios. Esqueleto torácico sin lesiones. Suturas esternales sin signos de dehiscencia.

Impresión:
Colección mediastínica adyacente a la aurícula derecha y colección líquida periaórtica, posiblemente hemáticas. Leve derrame pleural izquierdo. Atelectasias basales izquierdas. Enfisema pulmonar.